TC de tórax
Hallazgos: Tráquea y bronquios principales permeables. Pulmones bien insuflados de volumen y arquitectura conservados, no observo imagen de condensación. Tenue aumento de la densidad focal mal delimitado en segmento anterior del lóbulo superior izquierdo de aspecto inflamatorio. Superficies pleurales, pericardio sin alteraciones. Corazón y vasos mediastino de calibre y trayecto normal, no observo adenopatías hiliares o mediastínicas.
Impresión diagnóstica: Tenue foco de aspecto inflamatorio del lóbulo superior izquierdo.